Informe de TC de tórax
Hallazgos: Examen limitado por artefacto de movimiento. No se observan defectos de llene sugerentes de trombos en sistema arterial pulmonar hasta ramas segmentarias. Cámaras cardiacas de tamaño normal, sin desviación de septo y con relación VD/VI menor a 1. Aorta torácica de calibre normal, permeable Árbol tráqueo-bronquial principal permeable. Engrosamiento peribronquial. Engrosamiento de septos interlobulillares con áreas parcheadas con atenuación en vidrio esmerilado. Masas irregulares con áreas espiculadas en ambos lóbulos superiores con aspecto de fibrosis confluente asociada broquioloectasias y múltiples nódulos centrolobulillares. Moderado derrame pleural derecho y leve a izquierda, con atelectasia de segmentos adyacentes. Múltiples linfonodos mediastínicos aumentados de tamaño, algunos con calcificaciones periféricas en cascara de huevo.
Impresión diagnóstica: Examen sin evidencia de tromboembolismo pulmonar. Los hallazgos descritos en lóbulos superiores y los linfonodos con calcificaciones periféricas pueden estar en el contexto de neumoconiosis con fibrosis masiva progrsiva, como primera posibilidad exposición a sílice. Correlacionar con antecedentes. Signos de edema pulmonar. Moderado derrame pleural bilateral